TC de tórax
Hallazgos: Árbol tráqueo bronquial principal permeable. No se observan focos de condensación. Pequeños nódulos calcificados menores de 4 mm de aspecto benigno. Leve enfisema paraseptal de ambos lóbulos superiores, sin cambios. No se observa derrame pleural ni neumotórax. Grandes vasos mediastínicos de trayecto y calibre normales. Catéter venoso central con su extremo distal en vena cava superior. Ateromatosis cálcica en arco aórtico y arterias coronarias. Corazón de tamaño normal. No se observa derrame pericárdico. Linfonodos mediastínicos de tamaño normal. Nódulo tiroídeo izquierdo sin cambios. Esqueleto torácico sin lesiones.
Impresión: Examen sin cambios significativos respecto a estudio previo.